Informe de TC de tórax
Hallazgos: Tráquea permeable. Disminución de volumen del pulmón izquierdo. Masa pulmonar central izquierda de límites mal definidos, que se extiende al hilio y mediastino ipsilateral, asociado a engrosamiento de las paredes del bronquio fuente y bronquios lobares izquierdos, con disminución de su calibre y amputación del bronquio para el segmento apicoposterior del lóbulo superior y para el lóbulo medio. No es posible determinar compromiso de estructuras vasculares en este estudio no contrastado. Engrosamiento septal y del intersticio axial de las porciones evaluables del pulmón izquierdo y opacidades alveolares en el lóbulo inferior. Parénquima pulmonar derecho sin alteraciones significativas. Leve derrame pleural derecho. Engrosamiento pleural difuso y moderado derrame pleural izquierdo, que impresiona loculado en relación a la cisura mayor. Imágenes lineales hiperdensas pleurales izquierdas, ¿cambios postpleurodesis?. Corazón de tamaño conservado. Leve engrosamiento pericárdico difuso. Aorta y tronco de la arteria pulmonar de calibre conservado. Linfonodos supraclaviculares bilaterales, axilares izquierdos, prevasculares, paratraqueales superiores e inferiores y paracardiacos bilaterales aumentados de tamaño hasta 12 mm. Calcificación mamaria izquierda de 7 mm. Aumento de densidad del tejido adiposo subcutáneo de la región pectoral izquierda.
Impresión: Masa pulmonar izquierda de aspecto neoplásico concordante con diagnóstico de referencia, con extensión a hilio y mediastino ipsilateral. Leve derrame pleural derecho y moderado a izquierda, este último con signos de complicación. Adenopatías axilares, supraclaviculares y mediastínicas bilaterales. Compromiso intersticial pulmonar izquierdo, que puede corresponder a edema o a linfangitis carcinomatosa.